Informe de TC de tórax

Descripción de hallazgos:
Tráquea y vía aérea central permeable. Compromiso pulmonar bilateral caracterizado por áreas de aumento de la densidad en vidrio esmerilado asociadas a un patrón reticular fino intralobulillar, de distribución preferente peribroncovascular, y compromiso tanto en lóbulo superiores como inferiores, este patrón descrito no estaba presente en el estudio previo disponible. No hay lesiones pulmonares cavitadas, ni nodulares. Discreta atelectasia pasiva de los lóbulos inferiores. Derrame pleural bilateral de leve cuantía. Corazón y vasos del mediastino de calibre normal. Vía venosa central subclavia derecha con extremo en vena cava superior. Corazón de tamaño normal, derrame pericárdico laminar. Ganglios calcificados en la región subcarinal e hilio pulmonar derecho.

Impresión:
Compromiso pulmonar multifocal no evidente en estudio previo, el diagnóstico diferencial incluye hemorragia alveolar y etiología infecciosa (germen atípico, neumonía viral?). Leve derrame bilateral.